Informe de TC de tórax

Hallazgos:
Vía aérea principal permeable. No se observan imágenes de condensación. Disminución de volumen del lóbulo superior izquierdo, asociado a densidades irregulares, opacidades en vidrio esmerilado y bronquiectasias por tracción. Nódulos pulmonares derechos y nódulo subpleural del lóbulo inferior izquierdo de hasta 3 mm, sin variaciones respecto a examen previo. No se observa derrame pleural ni neumotórax. Grandes vasos mediastínicos de trayecto y calibre normales. Linfonodos mediastínicos de tamaño normal. Corazón de tamaño normal. Nódulo tiroideo derecho hipodenso de 12 mm.

Impresión:
Cambios pulmonares postactínicos en el lóbulo superior izquierdo. Pequeños nódulos pulmonares bilaterales de naturaleza indeterminada, estables en tamaño. Nódulo tiroideo derecho.